Informe de TC de tórax
Hallazgos: Vía aérea principal permeable. No se observan nódulos pulmonares sospechosos. Cambios de aspecto cicatriciales en la región apical del pulmón izquierdo. Han reaparecido algunos focos de relleno alveolar y opacidades en vidrio esmerilado peribroncovasculares de distribución central, en el segmento lateral del lóbulo medio y segmentos superior y basal anterior del lóbulo inferior derecho. El foco de similares características previamente descrito en el segmento basal posterior del lóbulo inferior derecho ha aumentado de tamaño. No se observa derrame pleural. Grandes vasos del mediastino de trayecto y calibre conservados. Corazón de tamaño normal. Linfonodos mediastínicos normales. Esqueleto torácico sin lesiones destructivas.
Impresión: Examen sin evidencias de diseminación secundaria. Reaparición de focos de relleno alveolar y en vidrio esmerilado pulmonares derechos, que sugieren neumonía organizada.